HALLAZGOS: Árbol tráqueo bronquial principal permeable. No se observa focos de condensación. No se observan nódulos pulmonares de carácter sospechoso. Pequeños granulomas calcificados derechos, de carácter benigno. Bandas atelectásicas en el lóbulo medio, língula y segmentos basales posteriores. Superficies pleurales y pericardio sin alteraciones. Corazón con leve aumento de su tamaño. Leve cantidad líquido pericárdico. Grandes vasos mediastínicos de trayecto y calibre conservados. Ateromatosis aórtica. No se observa linfonodos mediastínicos aumentados de tamaño. Esqueleto torácico sin lesiones óseas traumáticas ni infiltrativas evidentes. Cálculo renal izquierdo de 6 mm.
IMPRESIÓN: Pequeñas bandas atelectásicas basales.